Hallazgos:
Se obtiene adecuado contraste de la arteria pulmonar la cual se encuentra dilatada, alcanzando un diámetro de hasta 37 mm. Sus ramas segmentarias y subsegmentarias también presentan adecuado contraste, y se identifica un pequeño defecto de llene lineal, no oclusivo, ubicado en el segmento basal del lóbulo inferior derecho. Ha progresado significativamente el compromiso alveolar difuso del lóbulo derecho, sin cambios significativo del parénquima del lóbulo izquierdo. Moderado derrame pleural derecho de mayor cuantía que en examen previo. Derrame pleural izquierdo de menor cuantía. Tubo de drenaje en la base pulmonar izquierda y en el aspecto anterior del ápice ipsi lateral. Corazón aumentado de tamaño. Linfonodos mediastínicos aumentados de tamaño y número, sin cambios. Tubo traqueal bien situado. Fractura del 6 costilla izquierda en su arco posterior.

Impresión diagnóstica:
Pequeño trombo-embolismo parcial del segmento basal lateral del lóbulo inferior derecho sin signos de sobrecarga ventricular. Corazón aumentado de tamaño y signos de hipertensión pulmonar. Extensa condensación de parénquima pulmonar derecho de probable origen infeccioso. Moderado derrame pleural bilateral, a derecha de leve mayor cuantía que en examen previo. Disminución del derrame pleural izquierdo y el neumotórax. Adenopatías mediastínicas.